Descripción de hallazgos:
Árbol traqueo-bronquial principal permeable. Pulmones sin imágenes de condensación. Numerosos (mayor a diez) nódulos sólidos distribuidos al azar en forma bilateral. Los de mayor tamaño corresponden a un nódulo de 10 mm de diámetro en el segmento posterior del LII (imagen 117) y nódulo de 12 mm en el segmento posterior de LID (imagen 95). Superficies pleurales y pericardio sin alteraciones. Corazón de tamaño normal. Placas de ateroma calcificadas en la raíz aórtica, aorta abdominal y arterias coronarias. Grandes vasos mediastínicos de trayecto y calibre normales. No se observan linfonodos mediastínicos aumentados de tamaño. Esqueleto torácico sin lesiones traumáticas ni infiltrativas evidentes. Hernia hiatal con ascenso del cuerpo y fondo gástrico al tórax. Aumento de volumen y de densidad de partes blandas en el lecho tiroideo.

Impresión:
Numerosos nódulos pulmonares compatibles con lesiones secundarias. Aumento de densidad y volumen de partes blandas en el lecho tiroideo. Hernia hiatal. Ateromatosis aórtica y coronaria.